Informe de TC de tórax

Hallazgos:
Tráquea y bronquios principales permeables y de calibre conservado. No se observan imágenes de condensación. Nódulo subsólido, de morfología redondeada y de ubicación subpleural, en el segmento anterior del LSD, que mide 6 mm (Imagen 137). Granulomas calcificados. Superficies pleurales sin alteraciones. Corazón de tamaño normal, no se identifica derrame pericárdico. Grandes vasos mediastínicos de calibre conservado. Origen común de la arteria carótida izquierda y el tronco arterial braquicefálico, como variante anatómica. No se observan linfonodos aumentados de tamaño. Esqueleto torácico sin lesiones traumáticas ni infiltrativas evidentes.

Impresión:
Sin evidencias de bronquiectasias. Nódulo pulmonar subsólido en el LSD, inespecífico. Se recomienda controlar en 6-12 meses.